Hallazgos:
Árbol tráqueo-bronquial principal permeable. Imágenes endoluminales nodulares que se movilizan post tos, compatibles con contenido mucoso. Pulmones bien insuflados, sin imágenes de condensación. Escasas imágenes de enfisema pulmonar paraseptal. Nódulo sólido de 5 mm en el segmento apicoposterior del LSI y otro en vidrio esmerilado de 6 mm. en el segmento basal anterior del LID. No se observa derrame pleural. Engrosamientos subpleurales apicales bilaterales. Grandes vasos mediastínicos de trayecto y calibre normal. Placas de ateroma calcificadas en arco aórtico y arteria coronaria izquierda. No se observan linfonodos mediastínicos aumentados de tamaño. Linfonodos supraclaviculares aumentados de tamaño. Corazón de tamaño normal.

Impresión:
Examen sin hallazgos compatibles con enfermedad pulmonar difusa. Leve enfisema pulmonar. Pequeños nódulos pulmonares de naturaleza indeterminada. Linfonodos supraclaviculares aumentados de tamaño. Ateromatosis cálcica de aórta torácica y arteria coronaria izquierda.